TC de tórax
Descripción de hallazgos: Examen técnicamente adecuado, con buena opacificación de la arteria pulmonar y sus ramas. No se observan defectos de llene en el árbol arterial pulmonar compatibles con trombos. Tronco de la arteria pulmonar de 22 mm de diámetro. Origen común de TBC derecho y ACC izquierda como variante. Cámaras cardiacas de tamaño conservado, con relación VD/VI < 1. Calcificaciones en plano valvular aórtico. Grandes vasos mediastínicos sin alteraciones. Adenopatía subcarinal de 14 mm e hiliar derecha de 10 mm. Superficies pleurales y pericardio sin alteraciones. Árbol traqueo-bronquial principal permeable. Opacidades en vidrio esmerilado y focos de condensación de distribución predominantemente periférica y en segmentos medio-inferiores, que comprometen todos los lóbulos pulmonares, abarcan aproximadamente un 30-40% del parénquima pulmonar. Esqueleto torácico sin lesiones de aspecto agresivo.
Impresión diagnóstica: Sin evidencia de tromboembolismo pulmonar. Neumonía multifocal con patrón altamente sugerente de COVID-19. Pequeñas adenopatías mediastínicas e hiliares de aspecto reactivo.